TC de tórax
Hallazgos: Se obtiene contraste adecuado de la arteria pulmonar y sus ramas. El tronco y la arteria pulmonar se observa de calibre normal. No se observa defectos de llene sugerentes de trombo hasta ramas segmentarias. No se observa dilatación de las arterias bronquiales. Campos pulmonares con un patrón de atenuación normal, observándose sólo algunas finas bandas atelectásicas en los lóbulos inferiores. No se observa imágenes cicatriciales periféricas. No se observa derrame pleural. Finas calcificaciones parietales aórticas. No se observa linfonodos mediastínicos aumentados de tamaño. Corazón de tamaño normal. No se observa derrame pericárdico.